INFORME DE TC DE TÓRAX

ANTECEDENTES CLÍNICOS:
Control neumonía covid. Disnea. Se compara con tomografía del 25 octubre de 2020.

DESCRIPCIÓN DE HALLAZGOS:
Vía aérea permeable. Tenues opacidades en vidrio esmerilado bilaterales que afectan todos los lóbulos, de distribución periférica y peribroncovascular. No se observan focos de condensación o atelectasias pulmonares. Granuloma calcificado izquierdo. Pleura normal. Aorta y arteria pulmonar de calibre conservado. Corazón de tamaño normal. Linfonodos mediastínicos levemente aumentados de tamaño. Esófago de grosor conservado. Estructura ósea sin lesiones destructivas o infiltrativas.

IMPRESIÓN:
Opacidades en vidrio esmerilado bilaterales, que impresionan residuales de su neumonía covid.